Informe de TC de tórax

Hallazgos:
Árbol tráqueo-bronquial principal permeable. Grandes vasos mediastínicos de trayecto y calibre normal. Se observan imágenes de opacidad en vidrio esmerilado, con engrosamiento de intersticio subpleural e intralobulillar, bronquiolectasias por tracción, de compromiso periférico, de distribución homogénea. Escasa panalización. No se observan focos de condensación. No se observan nódulos sospechosos. No se observa derrame pleural. No se observa linfonodos mediastínicos aumentados de tamaño. Corazón de tamaño normal.

Impresión diagnóstica:
Signos compatibles con enfermedad intersticial pulmonar fibrosa con patrón sugerente de NSIP.